Hallazgos:
Tráquea y bronquio principales permeables. Atelectasia del LII y subsegmentarias del segmento basal posterior derecho. Ha aparecido opacidad nódular de 8 mm, en el segmento anterior del LSI (imagen 59). Moderado derrame pleural izquierdo, con marcado engrosamiento nodular de la pleura , y signos de invasión de la pared torácica hacia seno costofrénico, numerosos nódulos en el tejido adiposo extrapleural. A derecha se observa un nódulo pleural hacia posterior, sin derrame. Pericardio sin alteraciones. Corazón de tamaño normal. Grandes vasos mediastínicos de trayecto y calibre normales. Múltiples adenopatías mediastinicas de hasta 15 mm de diámetro menor, axiales izquierdas, paracardiacas, retrocrurales, y cervicales. Las adenopatías descritas son de mayor número y tamaño que en examen previo. Adenopatías en la región supraclavicular derecha hacia desplazamiento posterior, no evidentes en estudio previo. Esqueleto torácico con múltiples lesiones osteolíticas de aspecto neoplásico de vértebras dorsales - lumbares, en esternón y en arcos posteriores de costillas. Acuñamiento vertebral de T10, ya conocido, y de L1 a L4. El compromiso esquelético descrito no ha variado en forma significativa.

Impresión diagnóstica:
Control de mieloma, con franca progresión de enfermedad caracterizado por derrame pleural izquiedo neoplásico, asociado a una voluminosa masa pleural que invade el tejido adiposo extrapleural y la pared torácica, adenopatías de aspecto neoplásico mediastínicas, retrocrurales y cervicales. Nódulo pulmonar del LSI. Extenso compromiso del esqueleto visible, sin variación.